TOMOGRAFÍA COMPUTADA DE TÓRAX
DESCRIPCIÓN DE HALLAZGOS: Examen técnicamente adecuado, con buena opacificación de la arteria pulmonar y sus ramas. No se observan defectos de llene en el árbol arterial pulmonar compatibles con trombos. Tronco de la arteria pulmonar de 34 mm de diámetro. Cámaras cardiacas de tamaño conservado, con relación VD/VI < 1. Resto de los grandes vasos mediastínicos de trayecto y calibre normales. Adenopatías paratraqueales inferiores, subcarinales e hiliares de hasta 12 mm. Superficies pleurales y pericardio sin alteraciones. Árbol traqueo-bronquial principal permeable. Pulmones adecuadamente insuflados. Extensas opacidades en vidrio esmerilado con engrosamiento septal en patrón en empedrado, que comprometen todos los segmentos pulmonares, algo condensantes hacia los lóbulos superiores. Esqueleto torácico sin lesiones traumáticas ni infiltrativas evidentes.
IMPRESIÓN: Examen sin evidencias de tromboembolismo pulmonar. Hallazgos tomográficos altamente sugerentes de neumonía por COVID-19. Dilatación del tronco de la arteria pulmonar. Adenopatías mediastínicas e hiliares.